INFORME DE TC DE TÓRAX

HALLAZGOS:
Se obtiene adecuada opacificación de la arteria pulmonar y sus ramas, no evidenciándose defectos de llene hasta las ramas subsegmentarias. Arteria pulmonar de calibre conservado, midiendo hasta 23 mm a nivel del tronco. Cavidades cardiacas de tamaño normal, con relación VD/VI inferior a 1. No se observa derrame pericardico. Grandes vasos mediastínicos de calibre y trayecto normal. Árbol tráqueo-bronquial principal permeable. Pulmones bien insuflados con aumento difuso de la atenuación en vidrio esmerilado con patrón en mosaico, asociado a la presencia de nódulos centrolobulillares con densidad en vidrio esmerilado y retículo intralobulillar en sobre un fondo de parénquima normal. Enfisema centroacinar bilateral de predominio apical. No se observa derrame pleural. No se observa linfonodos mediastínicos aumentados de tamaño. Ascenso del fondo gástrico.

IMPRESIÓN:
Examen negativo para Tromboembolismo pulmonar. Hallazgos descritos del parénquima pulmonar que pueden estar en el contexto de neumonía descamativa, sin poder descartar infección por germen oportunista. Hernia hiatal